Hallazgos: Los focos de condensación periféricos y de distribución peribroncovascular han desaparecido, quedando algunas imágenes reticulares intralobulillares en la corteza de ambos pulmones que posiblemente representan compromiso fibroso residual dado que en algunas se aprecia de bronquiolectasias por tracción. El árbol traqueobronquial principal se observa permeable. Las estructuras vasculares mediastínicas se observan de calibre y trayecto normal. Abundantes placas calcificadas en las paredes aórticas y arterias coronarias. Cámaras cardiacas de tamaño normal. No se observa derrame pleural. Linfonodos en mediastino medio, menores de 10 mm de diámetro. También se observan algunos linfonodos en el espacio prevascular y aorta pulmonar, también menores de 1 cm de diámetro.
Impresión: Control de COP con escasas áreas de fibrosis cortical residual.